INFORME DE TC DE TÓRAX
ANTECEDENTES: Obs estenosis subclavia y tronco braquiocefálico.
DESCRIPCIÓN DE HALLAZGOS: Aorta torácica de trayecto y calibre conservado. Placas de ateroma en el cayado y aorta descendente, escasas en la raíz aórtica. La aorta ascendente mide 40 mm y la aorta descendente 29 mm. No se observan cambios inflamatorios de la pared. Troncos supraaórticos permeables y de calibre conservado, sin evidencias de estenosis. Particularmente la arteria subclavia izquierda de calibre normal sin zonas de estenosis. Arterias vertebrales permeables. Tronco de la arteria pulmonar aumentada de calibre, mide 34 mm. Retornos venosos pulmonares y sistémicos normales. Aterosclerosis coronaria. Corazón de tamaño normal. No se observan adenopatías mediastínicas o hiliares. Tráquea y bronquios permeables. Parénquima pulmonar sin focos de condensación o nódulos sospechosos. No se observa derrame pleural.
IMPRESIÓN: Aterosclerosis aórtica y coronaria. Leve dilatación de aorta ascendente. Examen sin evidencia de estenosis vasos supraaórticos. Aumento calibre del tronco de la arteria pulmonar.